INFORME DE TC DE TÓRAX

HALLAZGOS:
Adecuado contraste de la arteria pulmonar y sus ramas. No se observa defectos de llene sugerentes de trombos. Tronco de la arteria pulmonar de calibre normal, mide de 30 mm. Corazón de tamaño normal, con adecuada relación entre sus cámaras. No se observa derrame pericárdico. Aorta torácica permeable y de calibre conservado. No se observa derrame pleural. Glándula tiroides heterogénea, con pequeños nódulos. Linfonodos mediastínicos menores de 10 mm. Pequeña hernia hiatal por deslizamiento. Vía aérea principal permeable. Opacidades en vidrio esmerilado parcheadas pulmonares bilaterales peribroncovasculares y periféricas, asociadas a engrosamiento septal. Cambios fibróticos peribroncovasculares pulmonares bilaterales de predominio a derecha. No se observa panalización ni nódulos de aspecto sospechoso. Esqueleto torácico sin lesiones infiltrativas. Focos escleróticos costales bilaterales, con posiblemente focos de enostosis. Nódulos hipodensos hepático derecho y renal izquierdo de aspecto quístico.

IMPRESIÓN:
Sin evidencias de tromboembolismo pulmonar. Enfermedad pulmonar difusa con fibrosis peribroncovascular, no consistente con UIP. El vidrio esmerilado parcheado bilateral sugiere proceso agudo sobreagregado (inflamatorio o congestivo). Pequeña hernia hiatal. Nódulos tiroideos.